Tomografía computada de tórax
Hallazgos: Árbol traqueo-bronquial principal permeable. Pulmones sin imágenes de condensación. Persiste el pequeño nódulo pulmonar en el segmento lateral del lóbulo medio (imagen 236) de 5 mm y otro pequeño nódulo de 2 mm en el segmento anterior de lóbulo superior derecho (imagen 120), ambos sin cambios. Superficies pleurales y pericardio sin alteraciones. Corazón de tamaño normal. Grandes vasos mediastínicos de trayecto y calibre normales. Placas de ateroma calcificadas aórticas y vasos supraaórticos. No se observa linfonodos mediastínicos aumentados de tamaño. Esqueleto torácico sin lesiones traumáticas ni infiltrativas evidentes. Nódulo hipodenso tiroideo ístmico de 18 mm, sin cambios.
Impresión: Pequeños nódulos pulmonares derechos, sin cambios respecto a estudio previo. Resto del estudio sin variaciones.